INFORME DE TC DE TÓRAX
HALLAZGOS: Vía aérea principal permeable. Engrosamiento moderado de las paredes bronquiales bilateral, asociado a fenómenos de impactación mucosa. No se observa focos de condensación. No se observan nódulos pulmonares mayores de 4 mm. No se observa derrame pleural ni neumotórax. Arteria pulmonar de calibre normal. Aorta torácica de calibre conservado. Corazón de tamaño conservado. Linfonodos mediastínicos e hiliares de tamaño normal.
IMPRESIÓN: Signos inflamatorios bronquiales.